Informe de TC de tórax

Descripción de hallazgos:
Leve artefacto de movimiento respiratorio, que degrada la calidad de la imagen. Adecuado contraste de arteria pulmonar y ramas principales. No se observan defectos de llene sugerentes de trombos. Tronco de la arteria pulmonar de calibre normal, mide aproximadamente 26 mm. Corazón de tamaño normal, con una relación VD-VI menor de 1. Mínima cantidad de líquido pericárdico. Aorta torácica de calibre normal. Linfonodos mediastínicos de tamaño normal. Vía aérea principal permeable. No se observan focos de condensación. Fenómenos atelectásicos en los lóbulos inferiores. No se observa derrame pleural ni neumotórax. Pequeña hernia hiatal por deslizamiento. Esteatosis hepática difusa.

Impresión:
Examen sin evidencias de tromboembolismo pulmonar.